TC de tórax
Hallazgos: Tráquea y bronquios principales permeables. Tubo traqueal correctamente posicionado. Vía venosa central yugular izquierda con extremo distal en VCS. Sonda enteral con extremo distal en estomago. Leve derrame pleural bilateral. No se observa neumotórax. Atelectasias en los segmentos posteriores de ambos lóbulos inferiores. En el lóbulo inferior izquierdo, se observan tenues opacidades en vidrio esmerilado de bronquiales. Opacidades lineares subpleurales posteriores en LSD y lóbulos inferiores, inespecíficas. Enfisema centrolobulillar bilateral. Superficie pericárdica sin alteraciones. Corazón de tamaño normal. Grandes vasos mediastínicos de trayecto y grosor normales. Ateromatosis aortica calcificadas. No se observan linfonodos aumentados de tamaño. Cambios degenerativos en columna dorsal. No se observan lesiones traumáticas ni que sugieran infiltración ósea.
Impresión: Atelectasias bibasales asociadas a leve derrame pleural bilateral. Escasas opacidades peribronquiales en el lóbulo inferior izquierdo de aspecto inflamatorio. Enfisema centrolobulillar. Ateromatosis aortica.